HALLAZGOS: Tráquea y bronquios principales permeables. Estructuras mediastínicas de trayecto y calibre normales. Antecedente clínico: Síndrome consuntivo en estudio. Hallazgos. Tráquea y bronquios principales permeables. Grandes vasos mediastínicos de trayecto y calibre normales. Escasas placas calcificadas en las paredes aórticas. Corazón de tamaño normal. Pericardio fino. No se observa linfonodos mediastínicos aumentados de tamaño. Pequeño traqueocele posterolateral derecho. Bandas atelectásicas subsegmentarias en el lóbulo inferior izquierdo y segmento lingular inferior.. Escasas densidades pulmonares subpleurales en el lóbulo inferior derecho, inespecíficas.
IMPRESIÓN: Ateromatosis aórtica.